Informe de TC de tórax

Hallazgos:
Aorta torácica de calibre y trayecto conservados en todos sus segmentos. Normal nacimiento, trayecto y calibre de arteria subclavia izquierda, arteria carótida común izquierda y tronco innominado. Han regresado los signos inflamatorios de la pared vascular visibles en estudio anterior. Persiste disminución de calibre de la arteria subclavia derecha distal, menor que en estudio anterior y han disminuido los signos inflamatorios de la pared. Existe una buena opacificación de la arteria pulmonar y sus ramas, sin defectos de llene sugerentes de trombos ni signos inflamatorios vasculares. Tronco de la arteria pulmonar de 20mm. de diámetro. Cámaras cardiacas de tamaño conservado, con relación VD/VI < 1. Grandes vasos mediastínicos sin alteraciones. No se observan linfonodos mediastínicos aumentados de tamaño. Superficies pleurales y pericardio sin alteraciones. Árbol traqueo-bronquial principal permeable. Pulmones adecuadamente insuflados, sin imágenes de condensación ni nódulos. Esqueleto torácico sin lesiones.

Impresión:
Examen sin signos inflamatorios parietales de vasos intratorácicos. Estenosis de la arteria subclavia distal derecha. Disminución de los cambios inflamatorios de la pared.